INFORME DE TC DE TÓRAX
HALLAZGOS: Árbol traqueo-bronquial principal permeable. Secreciones traqueales. Leve dilatación bronquial cilíndrica en língula, lóbulo medio y lóbulos inferiores. Impactaciones mucosas de la vía aérea periférica. No se observa imágenes de condensación ni nódulos sospechosos. No se observa derrame pleural. Corazón de tamaño normal. Leve derrame pericárdico. Falta de representación de las venas yugular interna y braquiocefálica izquierda, en su lugar se observa algunas venas de menor calibre y drenaje por colaterales mediastínicas y de la pared torácica hasta la vena cava superior. El resto de los grandes vasos mediastínicos es de trayecto y calibre normales. Ateromatosis calcificada de la aorta. No se observa linfonodos mediastínicos aumentados de tamaño. Lesión ósea hiperdensa de bordes bien definidos, en la lamina derecha de D8, de aspecto no agresivo, impresiona corresponder a foco de enostosis..
IMPRESIÓN: Leve derrame pericárdico. Signos de trombosis venosa crónica yugular interna y braquiocefálica izquierdas. Ateromatosis aórtica calcificada.